Informe de TC de tórax
Hallazgos: Tráquea y bronquios fuentes permeables. Grandes vasos mediastínicos de calibre y trayecto conservado. Pulmones bien insuflados. No observo condensaciones ni nódulos. No observo derrame pleural ni neumotórax. Corazón de tamaño normal. No observo linfonodos mediastínicos aumentados de tamaño.
Impresión: Examen sin hallazgos de significado patológico.